Descripción de hallazgos: Examen técnicamente adecuado, con buena opacificación de la arteria pulmonar y sus ramas. No se observan defectos de llene en el árbol arterial pulmonar compatibles con trombos. Tronco de la arteria pulmonar de 33 mm de diámetro. Cámaras cardiacas de tamaño conservado, con relación VD/VI < 1. Grandes vasos mediastínicos sin alteraciones. Ateromatosis mixta de aorta y placas calcificadas en vasos coronarios. No se observan linfonodos mediastínicos aumentados de tamaño. Superficies pleurales y pericardio sin alteraciones. Árbol traqueo-bronquial principal permeable. Extensas focos en vidrio esmerilado con áreas de relleno alveolar y engrosamiento intersticial en patrón "crazy-paving" en todos los lóbulos pulmonares, de ubicación periférica y de mayor tamaño en los lóbulos inferiores. Además se visualizan pequeños focos de condensación en el segmento medial del lóbulo medio, língula inferior, segmentos basal anterior, posterior y lateral del lóbulo inferior derecho y segmentos superior, posterior y lateral del lóbulo inferior izquierdo. Esqueleto torácico sin lesiones. Cambios degenerativos de la columna vertebral. Nódulos tiroideos hipodensos ambos lóbulos, de hasta 10 mm a derecha. Se identifica una imagen redondeada de bordes y centro calcificados en la vesícula, compatible con cálculo. Disminución de la densidad hepática sugerente de esteatosis hepática.
Impresión: Examen sin evidencias de tromboembolismo pulmonar. Hallazgos descritos son altamente sugerente neumonía por covid-19. Dilatación del tronco arteria pulmonar. Ateromatosis aortocoronaria. Bocio multinodular. Colelitiasis. Esteatosis hepática.